INFORME DE TC DE TÓRAX
ANTECEDENTES: Disnea.
DESCRIPCIÓN DE HALLAZGOS: Vía aérea permeable. Secreciones en la tráquea. Parénquima sin focos de condensación ni nódulos mayores de 5 mm. Leve cantidad de líquido pleural bilateral. Aorta de trayecto y calibre conservado, algunas placas de calcio en la aorta y las arterias coronarias. Aumento calibre de la arteria pulmonar, mide 33 mm. Corazón de tamaño normal. Leve derrame pericárdico. Linfonodos hiliares y mediastínicos de tamaño normal. Esófago de grosor conservado. Estructura ósea sin lesiones destructivas o infiltrativas.
IMPRESIÓN DIAGNÓSTICA: Leve derrame pleural y pericárdico. Aumento calibre de la arteria pulmonar.